Tomografía computada de tórax
Hallazgos: Árbol traqueo-bronquial principal permeable. No se observan focos de condensación ni nódulos pulmonares de carácter sospechoso. Leve engrosamiento liso de los septos interlobulillares. Significativa elevación del hemidiafragma derecho, asociado a atelectasia compresiva del lóbulo inferior. Bandas atelectásicas subsegmentarias en ambas bases. Superficies pleurales y pericárdica sin alteraciones. Aumento severo del tamaño de la aurícula izquierda. Aorta elongada, con placas de ateromas calcificadas en la aorta y de origen de los vasos supraaórticos. Resto de los vasos mediastínicos de calibre y trayecto conservados. Linfonodo paratraqueal inferior de 13 mm. Leve dilatación difusa del esófago torácico. Esqueleto torácico sin lesiones traumáticas ni infiltrativas evidentes.
Impresión: Crecimiento de la aurícula izquierda, signos de edema pulmonar intersticial. Ateromatosis aórtica. Leve dilatación esofágica, sugerente de un trastorno motor. Adenopatía mediastínica aislada, inespecífica. Atelectasia basal mayor a derecha, signos de posible parálisis diafragmática derecha.